TC de tórax
Hallazgos: Vía aérea principal permeable. No se observa imágenes de condensación. Nódulo pulmonar sólido de 6 mm en el segmento medial del lóbulo medio y nódulo de 5 mm en el segmento apicoposterior del lóbulo superior izquierdo, sin cambios respecto a estudios previos. Numerosos nódulos pulmonares subpleurales bilaterales menores de 10 mm, sin cambios. No se observa derrame pleural ni neumotórax. Grandes vasos mediastínicos de trayecto y calibre normales. Corazón de tamaño normal. Linfonodos mediastínicos de hasta 10 mm, sin variaciones.
Impresión diagnóstica: Nódulos pulmonares y subpleurales bilaterales de naturaleza indeterminada, estables respecto a exámenes previos.